HALLAZGOS: Tráquea y bronquios permeables, de calibre conservado. No se identifica derrame pleural, persiste leve atelectasia basal posterior izquierda y bandas atelectásicas subsegmentarias basal derecho. En el lóbulo segmento posterior del lobulo superior derecho persiste una opacidad nodular de contorno irregular, de aproximadamente 15 mm de diametro, con broncograma en su interior. Presenta discreto aumento de tamaño comparando con primer examen. Pequeño nodulo pulmonar solido periferico de 2 mm en este lobulo. . Corazón y grandes vasos sin cambios. No se observan adenopatías mediastínicas. Reacción perióstica focal en el arco posterior de la sexta y septima costilla izquierda por fenómenos reparativos.
IMPRESIÓN: Nodulo pulmonar del LSD. Sus características morfológicas y el discreto aumento de tamaño le confieren caracter sospechoso de malignidad.